Informe de TC de tórax
Hallazgos: Examen técnicamente adecuado, con buena opacificación de la arteria pulmonar y sus ramas. Defecto de llene parcial, hipodenso, excéntrico de la arteria pulmonar derecha, en estrecha relación con la vena cava superior contrastada, que determina artefacto de endurecimiento del haz a este nivel. Se asocia a disminución de calibre de sus ramas hacia los segmentos basales y apical del pulmón derechos en comparación a estudio previo. Tronco de la arteria pulmonar de 29 mm de diámetro. Cámaras cardiacas con relación VD/VI > 1. Resto de grandes vasos mediastínicos sin alteraciones. Ateromatosis cálcica de la aorta torácica. No se observan linfonodos mediastínicos aumentados de tamaño. Ganglios calcificados en la región subcarinal y paratraqueal. Superficies pleurales y pericardio sin alteraciones. Árbol traqueo-bronquial principal permeable. Desviación de la tráquea hacia la derecha por retracción del lóbulo superior derecho. Atelectasia cicatricial total del LSD y LM, y parcial del LSI y língula. Extensas bronquiectasias de distribución difusa asociadas a imágenes de impactación mucosa y opacidades irregulares periféricas de lóbulos superiores de aspecto cicatricial, sin cambios significativos respecto a estudios previos. Esqueleto torácico sin lesiones traumáticas ni infiltrativas evidentes. Hernia hiatal por deslizamiento, con ascenso del estómago.
Impresión: Defecto de llene parcial, hipodenso, excéntrico de la arteria pulmonar derecha, que puede corresponder a un artefacto versus tep crónico, sin cambios significativos respecto a estudio previo., Signos de hipertensión pulmonar. Extensas secuelas parequimatosas pulmonares con atelectasias cicatriciales bilaterales de predominio en lóbulos superiores. Bronquiectasias difusas, asociada a impactación mucosa en vía aérea pequeña. Hernia hiatal por deslizamiento. Ateromatosis aórtica.